Descripción de hallazgos: Árbol traqueo-bronquial principal permeable. Atelectasia parcial del lóbulo inferior izquierdo en relación a moderado derrame pleural izquierdo, con extensión intracisural, con densidad de agua. Bandas atelectásicas basales derechas. Pequeños quistes aéreos subpleurales bilaterales aislados. No se identifica nódulos pulmonares. Corazón de tamaño normal. Pericardio sin alteraciones. Grandes vasos mediastínicos de trayecto y calibre normales. Linfonodo paracardíaco derecho de 7 mm y pequeñas adenopatías en cadena mamaria interna derecha de hasta 6 mm. Lesión esclerótica de aspecto no agresivo en el quinto arco costal izquierdo. No se observa lesiones óseas destructivas. Mínimo enfisema de partes blandas de la pared toracoabdominal.
Impresión: Atelectasia parcial del lóbulo inferior izquierdo. Moderado derrame pleural izquierdo. Pequeñas adenopatías en cadena mamaria interna derecha y paracardíaca derecha.